TC de tórax

Hallazgos:
Tráquea y bronquios principales permeables. Leve engrosamiento de paredes bronquiales. Parénquima: Sin focos de condensación ni nódulos mayores de 5 mm. Banda atelectásicas subsegmentarias basales. Leve enfisema paraseptal y centroacinar. Pleura normal Corazón de tamaño normal. No se visualiza derrame pericárdico. Aorta de trayecto y calibre conservado. Mínima ateromatosis cálcica aórtica. Tronco de la arteria pulmonar mide 22 mm. Esófago distendido con líquido interior y pared de grosor normal. No se observan linfonodos mediastínicos aumentados de tamaño. Tiroides levemente aumentada de tamaño con pequeños nódulos en su espesor. Esqueleto torácico sin lesiones de aspecto agresivo

Impresión diagnóstica:
Leve enfisema. Bocio nodular.